Tomografía computada de tórax
Hallazgos: Árbol traqueo-bronquial principal permeable. Pulmones sin imágenes de condensación. Opacidad nodular en vidrio esmerilado de 5 mm en el segmento apical del LSD (imagen 47, serie 1) y otro en el segmento apicoposterior del LSI (imagen 36). Superficies pleurales y pericardio sin alteraciones. Corazón de tamaño normal. Calcificaciones en territorio de arterias coronarias. No se observa contacto directo de cámaras cardiacas con la pared posterior del esternón. Aorta de trayecto y calibre normal. Escasas placas calcificadas en las paredes del arco aórtico. No se observa placas calcificadas en las paredes de la aorta ascendente. No se observan linfonodos mediastínicos aumentados de tamaño. Esqueleto torácico sin lesiones.
Impresión diagnóstica: Ateromatosis aortica y coronaria. Pequeños nódulo pulmonares subsólidos . Se sugiere control.